TOMOGRAFÍA COMPUTADA DE TÓRAX

HALLAZGOS:
Árbol tráqueo-bronquial principal permeable. Grandes vasos mediastínicos de trayecto y calibre normal. Pulmones bien insuflados; numerosas imágenes en vidrio esmerilado bilateral centrolobulillares, predominando en ambas bases pulmonares. Los 3 nódulos descritos en examen previo permanecen sin cambios. Banda cicatricial en segmento posterior del lóbulo inferior derecho. No se observa derrame pleural. No se observa linfonodos mediastínicos aumentados de tamaño. Corazón de tamaño normal. Divertículo esofágico en la región superior del mediastino de 3 x 2 cm con contenido y gas en su interior

IMPRESIÓN DIAGNÓSTICA:
Divertículo esofágico superior. Focos de vidrio esmerilado bilateral inespecífico sospechoso de bronquiolitis inflamatoria o celular y que sugiere aspiración.